Hallazgos:
Examen limitado por artefacto movimiento. Árbol traqueo-bronquial principal y sus ramas se observan permeables. Engrosamiento septal bilateral reticular de predominio central, asociado a áreas de opacidad difusa en vidrio esmerilado, compatible con congestión pulmonar. Bandas atelectásicas basales posteriores izquierda. Nódulo parcialmente definido en el segmento antero-medial del lóbulo inferior izquierdo que mide 3,6 mm. No se identifican claros focos de condensación. Derrame pleural bilateral mayor a derecha. Corazón aumentado de tamaño asociado a la presencia de derrame pericárdico leve. Aumento del calibre de la arteria pulmonar la cual mide en su tronco 3,5 cm. No se identifican linfonodos mediastínicos aumentados de tamaño.

Impresión:
Signos de edema pulmonar. Aumento del tamaño cardiaco. Derrame pericárdico. Derrame pleural bilateral. Signos de hipertensión pulmonar.